Tomografía computada de tórax

Hallazgos:
Examen técnicamente adecuado, con buena opacificación de la arteria pulmonar y sus ramas. No se observan defectos de llene en el árbol arterial pulmonar compatibles con trombos. Tronco de la arteria pulmonar de 23 mm de diámetro. Cámaras cardiacas de tamaño conservado, con relación VD/VI < 1. Grandes vasos mediastínicos sin alteraciones. No se observan linfonodos mediastínicos aumentados de tamaño. Superficies pleurales y pericardio sin alteraciones. Árbol traqueo-bronquial principal permeable. Pulmones adecuadamente insuflados, sin imágenes de condensación ni nódulos. Escasas imágenes de enfisema paraseptal en ápices bilateral mayor a derecha. Múltiples lesiones osteolíticas, algunas con bordes escleróticos multisegmentarias.

Impresión:
Examen negativo para TEP. Escaso enfisema paraseptal. Múltiples lesiones osteolíticas vertebrales multisegmentarias, que se sugiere estudiar dirigidamente.